TC de tórax

Hallazgos:
EPOC descompensada, sospecha de condensación derecha. Hallazgos. Vía aérea central permeable. Enfisema pulmonar paraseptal sustancial y centrolobulillar avanzado destructivo. Bula de 48 mm en el segmento medial del lóbulo medio. Ocupando gran parte del lóbulo superior derecho, centrada en el segmento anterior, se observa una masa redondeada de aproximadamente 10 x 7 cm, con realce de periférico y centro hipodenso, con algunas calcificaciones lineales en su interior, contacta la pared torácica, sin identificarse el plano adiposo extrapleural, determina compresión de las estructuras broncovasculares adyacentes. Se asocia a condensación - atelectasia distal del segmento anterior del mismo lóbulo y a otros pequeños focos de condensación parcheados apicales y posteriores. También se observa pequeños focos de condensación en los segmentos superior, basal medial y basal posterior del lóbulo inferior derecho. Leve derrame pleural derecho. Grandes vasos mediastínicos permeables. Tronco arteria pulmonar dilatado, mide 35 mm. Calcificación parietal aórtica. Corazón de tamaño normal, no se observa derrame pericárdico. Linfonodos paratraqueal inferior derecho de 10 mm, axilar derecho de 14 mm e hiliar derecho de 18 mm. Sin lesiones óseas de carácter agresivo.

Impresión:
Masa pulmonar de lóbulo superior derecho, de aspecto neoplásico, según lo descrito, con condensación - atelectasia asociada distal y pequeños focos de condensación en el lóbulo inferior derecho. Leve derrame pleural derecho. Enfisema pulmonar avanzado. Dilatación de la arteria pulmonar. Adenopatías hiliar, axilar y mediastínica derechas. ateromatosis aórtica.